Informe de TC de tórax
Descripción de hallazgos: Árbol traqueobronquial principal permeable. Persisten tenues opacidades centrolobulillares en vidrio esmerilado en el segmento basal posterior del LII. Pequeño nódulo sólido de 3 mm en el segmento apical del LSD (imagen 49), sin cambios respecto a estudio previo. No se observan otros nódulos. No se identifican focos de condensación, derrame pleural ni neumotórax. Corazón de tamaño normal. No se observa derrame pericárdico. Grandes vasos mediastínicos de calibre normal. El tronco de la arteria pulmonar mide 23 mm. Ateromatosis cálcica del arco aórtico. No se identifican adenopatías mediastínicas. No se observan lesiones óseas de aspecto agresivo. Reservorio de quimioterapia en región pectoral izquierda, con extremo distal del catéter en vena cava superior.
Impresión: Pequeño nódulo pulmonar en el LSD, estable. Tenues opacidades centrolobulillares basales izquierdas. Ateromatosis aórtica.